Tomografía computada de tórax

Hallazgos:
Árbol tráqueo-bronquial principal permeable. Grandes vasos mediastínicos de trayecto y calibre normales. Placas hipodensas parietales aórticas. Ha aparecido un trombo hipodenso en el arco aórtico distal, que protruye hacia el lumen. Linfonodos en cadena mamaria interna derecha de hasta 6 mm, que previamente medía 14 mm. Linfonodo paracardíaco derecho de 7 mm que previamente medía 3 mm. Bandas parenquimatosa apical izquierda que determina retracción de los bronquios adyacentes, de aspecto cicatricial y bandas atelectásicas bibasales. Pulmones sin imágenes de condensación. Pequeño nódulo de 2 mm en el segmento apicoposterior de lóbulo superior izquierdo (imagen 139), sin cambios. Pequeño nódulo calcificado de 2 mm ubicado en segmento lateral del LM, benigno. No se observa derrame pleural ni pericárdico. Corazón de tamaño normal. Nódulo hipodenso tiroideo derecho de 12 mm. Pequeñas imágenes líticas de bordes escleróticos en cuerpos y elementos posteriores de vértebras cervicales inferiores y dorsales superiores, sin cambios.

Impresión:
Adenopatías mamarias internas y paracardiaca a derecha, de mayor tamaño que en examen previo. Ateromatosis aórtica, con aparición de pequeño trombo en el lumen del arco aórtico. Resto sin cambios significativos.